TOMOGRAFÍA COMPUTADA DE TÓRAX

DESCRIPCIÓN DE HALLAZGOS:
Árbol traqueo-bronquial principal permeable. Se identifica algunos nódulos en pulmón izquierdo, los mayores en los segmentos basales posterior y lateral del lóbulo inferior izquierdo de 5 mm y otros más pequeños a derecha. Áreas de retículo basales periféricas en pulmón izquierdo. Ascenso del hemidiafragma derecho. Atelectasia del lóbulo medio y de segmentos basales lateral y posterior del lóbulo inferior derecho. No se observa derrame pleural ni pericárdico. Corazón de tamaño normal. Algunas calcificaciones coronarias. Marcapasos en plano subcutáneo de región pectoral izquierda, con electrodos en ventrículo y aurícula derechos. Grandes vasos mediastínicos de configuración normal. Placas calcificadas parietales en aorta, en subclavia derecha y en tronco arterial braquiocefálico. Adenopatía retrocrural derecha de 7 mm. No se observa otros linfonodos mediastínicos mayores a 10 mm. No se observa lesiones infiltrativas en el esqueleto torácico. Calcificaciones en arteria esplénica. Aumento de densidad del tejido adiposo adyacente a los vasos subclavios derechos, pudieran corresponder a cambios inflamatorios.

IMPRESIÓN DIAGNÓSTICA:
Nódulos pulmonares bilaterales de aspecto inespecífico. Escasas áreas de fibrosis en región basal izquierda. Pequeña adenopatía retrocrual derecha, inespecífica. Ateromatosis aórtica, coronaria y de vasos supraaórticos.